TC de tórax

Descripción de hallazgos:
Se obtiene contraste adecuado de la arteria pulmonar hasta ramas segmentarias. No se identifican defectos de llene sugerente de trombo. Tronco de la arteria pulmonar de calibre normal. Relación VD VI menor a 1. Tráquea y bronquios principales permeables. Pulmones hipoinsuflados. Focos de condensación en ambos lóbulos inferiores, asociadas a signos de disminución de volumen . No se observa derrame pleural.

Impresión:
Sin evidencias de tromboembolía pulmonar.